INFORME DE TC DE TÓRAX
DESCRIPCIÓN DE HALLAZGOS: Vía venosa central subclavia derecha con su extremo distal en vena cava superior. Árbol traqueo bronquial principal de calibre conservado y permeable. Engrosamiento de septos interlobulillares, con compromiso del intersticio axial. Condensaciones pulmonares en los segmentos basales de ambos lóbulos inferiores. Derrame pleural bilateral, de moderada cuantía. Pequeños nodulos pulmonares de naturaleza indeterminada. No se observa neumotórax. Aorta torácica y troncos arteriales supraaórticos de calibre conservado. Calcificaciones aórticas parietales. El tronco de la arteria pulmonar mide hasta 32 mm. Corazón aumentado de tamaño sin derrame pericárdico, con calcificaciones coronarias. No se identifican adenopatías mediastínicas.
IMPRESIÓN: Signos de congestión pulmonar. Condensaciones pulmonares bibasales, posiblemente por atelectasia pasiva. Derrame pleural bilateral de moderada cuantía. Nódulos pulmonares derechos de naturaleza indeterminada. Signos de hipertensión pulmonar.